Informe de TC de tórax
Descripción de hallazgos: Paciente en decúbito lateral derecho. Se logra adecuado contraste a nivel de arteria pulmonar y ramas segmentarias. La evaluación de los lobulos inferiores está limitada por artefactos de movimiento. No se observan defectos de llene sugerentes de trombos. Arteria pulmonar a nivel de la bifurcación de calibre normal. Cámaras cardiacas de tamaño normal, sin desviación de septo y con relación VD/VI menor a 1. Árbol tráqueo-bronquial principal permeable. Grandes vasos mediastínicos de trayecto y calibre normal. Abundantes calcificaciones en el plano valvular aortico. Calcificaciones en arterias coronarias. Acentuado enfisema centrolobulillar. En ambos pulmones se observa algunas densidades centrolobulillares que posiblemente corresponder a bronquiolitis infecciosa. No se observa derrame pleural. No se observa linfonodos mediastínicos aumentados de tamaño. Aplastamiento de la octava vertebra dorsal, con leve retropulsión de su muro posterior.
Impresión diagnóstica: Examen negativo para tromboembolismo pulmonar. Densidades centrolobulillares pulmonares, posiblemente de naturaleza infecciosa. Controlar. Aplastamiento de la octava vértebra dorsal. Abudantes calcificaciones del plano valvular aórtico ¿estenosis?